TC de tórax
Hallazgos: Vía aérea principal permeable. Persiste el nódulo de 7 mm en el segmento anterior del LSD (imagen 109), sin cambios. Tampoco han variado los pequeños nódulos bilaterales de hasta 4 mm descritos en estudio previo. No han aparecido nuevos nódulos pulmonares. Opacidad de 7 mm en el segmento anterior del LSD, de aspecto atelectásico. No se observa focos de condensación. No se identifica derrame pleural ni pericárdico. Corazón de tamaño normal. Grandes vasos mediastínicos de calibre normal. Menor calibre de vena yugular interna izquierda. Mayor tamaño de una adenopatía paraesofágica inferior derecha de 10 mm. Adenopatías retrotraqueales de hasta 10 mm, sin cambios. Linfonodo paracardíaco derecho de 3 mm. Acuñamiento anterior y hundimiento de la plataforma superior del cuerpo vertebral T12, , no presente en tomografía anterior. Leve dilatación esofágica, con contenido líquido aéreo, hernia hiatal por deslizamiento y varices periesofágicas.
Impresión: Pequeños nódulos pulmonares bilaterales, sin cambios. Adenopatía paraesofágicas y retrotraqueales. Fractura por aplastamiento de T12. Resto del estudio sin cambios.